Tomografía computada de tórax
Descripción de hallazgos: Árbol traqueobronquial principal permeable. Grandes vasos mediastínicos de trayecto y calibre normal. Banda atelectásica en língula y lóbulo medio, con algunas bronquiectasias cilíndricas. Nódulo de 4 mm en el segmento posterior del lóbulo superior derecho. Nódulo de 4 mm en el segmento basal anterior del lóbulo inferior derecho adosado a la cisura mayor, que probablemente corresponda a linfonodo intrapulmonar. No se observa derrame pleural. No se observa linfonodos mediastínicos aumentados de tamaño. Corazón de tamaño normal.
Impresión: Pequeños nódulos pulmonares derechos de aspecto indeterminado.